TC de tórax
Descripción de hallazgos: Árbol tráqueo bronquial principal permeable. Se observa disminución del compromiso pulmonar intersticial respecto de estudios previos, evidenciado por reducción de las opacidades reticulares subpleurales y de las bronquiectasias por tracción, que ahora son escasas. Ya no se observa los focos en vidrio esmerilado visualizados en estudios previos. No se visualiza focos de condensación ni nódulos de carácter sospechoso. Superficies pleurales y pericardio sin alteraciones. Corazón de tamaño normal. Grandes vasos mediastínicos de calibre y trayecto normales. Tronco de la arteria pulmonar de 26 mm de diámetro. No se observa linfonodos mediastínicos aumentados de tamaño. Esqueleto óseo sin lesiones destructivas evidentes. Pequeña hernia hiatal por deslizamiento. Hernia de Bochdalek derecha con contenido adiposo. Nódulo tiroideo izquierdo, estable.
Impresión diagnóstica: Sin evidencia de compromiso secundario torácico de primario conocido. Enfermedad pulmonar intersticial, con remisión parcial respecto de estudios previos.